HALLAZGOS:
Adecuado contraste de arteria pulmonar y ramas principales. No se observa defectos de llene sugerente de trombos. Tronco de la arteria pulmonar mide 30 mm. Corazón de tamaño conservado, con una relación VD-VI menor a 1. Aorta torácica de calibre normal, con algunas placas de ateroma parietales calcificadas. Numerosos linfonodos aumentados de tamaño axilares, supraclaviculares, mediastínicos e hiliares, los de mayor tamaño de hasta 22 mm en al región subcarinal. Vía aérea principal permeable. Engrosamiento del intersticio axial bilateral y de algunos septos. Leve derrame pleural bilateral, con engrosamiento de aspecto lineal de la pleura. Atelectasia parcial de los lóbulos inferiores. No se observa neumotórax. Fracturas costales derechas de aspecto antiguo. Incidentalmente se ve ganglios aumentados de tamaño en torno al tronco celiaco y omentales.

IMPRESIÓN:
Examen sin evidencias de tromboembolismo pulmonar. Aumento de calibre del tronco de la arteria pulmonar. Leve derrame pleural bilateral, asociado a engrosamiento lineal de las hojas pleurales. Signos de edema intersticial pulmonar bilateral. Adenopatías axilares, supraclaviculares y mediastínicas bilaterales. Adenopatías intrabdominales, se sugiere complementar estudio con TC de abdomen y pelvis. Ateromatosis cálcica aórtica.